TC de tórax

Hallazgos:
Examen técnicamente adecuado, con buena opacificación de la arteria pulmonar y sus ramas. No se observan defectos de llene en el árbol arterial pulmonar compatibles con trombos. El tronco de la arteria pulmonar mide 27 mm. Cámaras cardíacas de tamaño conservado, con relación VD/VI menor a 1. Grandes vasos mediastínicos de trayecto y calibre normal. Placas calcificadas en el arco aórtico. Catéter venoso subclavio derecho con extremo distal en vena cava superior. Derrame pleural bilateral, leve a izquierda y laminar a derecha. No se observa adenopatías mediastínicas. Algunos linfonodo calcificados. Árbol traqueobronquial principal permeable. No se observan focos de condensación. Nódulo pulmonar de 3 mm en el lóbulo medio (imagen 171). Atelectasias subsegmentarias de los lóbulos inferiores. Secuelas de fractura de tercer y cuarto arco costal posterior derecho. Dos sondas enterales avanzadas en estómago.

Impresión:
Examen sin evidencia de tromboembolismo pulmonar. Derrame pleural bilateral, leve izquierda y laminar a derecha. Nódulo pulmonar derecho de naturaleza indeterminada, sin cambios.